Informe de TC de tórax

Hallazgos:
Han desaparecido las opacidades pulmonares en vidrio esmerilado. Persisten las densidades reticulares intralobulillares en los lóbulos inferiores. No han aparecido nuevos nódulos pulmonares (y los preexistentes, menores de 1 cm, no presentan cambios significativos). Las adenopatías subcarinales no presentan cambios significativos, miden aproximadamente 3,4 x 2,2 cm en sus ejes principales. Los linfonodos paratraqueales y aorto-pulmonares tampoco presentan cambios significativos. No han aparecido nódulos pulmonares. Cámaras cardíacas de tamaño normal. Las estructuras vasculares mediastínicas no presentan alteraciones. Catéter de quimioterapia en vena cava superior.

Impresión:
Las lesiones mediastínicas y pulmonares se observan estables en tamaño. Desaparición de las opacidades en vidrio esmerilado.